TC DE TÓRAX

HALLAZGOS:
Vía aérea principal permeable. Atelectasia parcial y bronquiectasias de ambos lóbulos superiores de aspecto secuelar. Algunos nódulos centrolobulillares, focos de ocupación del espacio aéreo periférico, peribronquiales y leve vidrio esmerilado en ambos lóbulos superiores y en segmento superior en ambos lóbulos inferiores. Área de menor atenuación en el parénquima pulmonar que sugieran atrapamiento aéreo. Superficies pleurales y pericardio sin alteraciones. Grandes vasos mediastínicos de calibre conservado. Corazón de tamaño normal. No se observan linfonodos mediastínicos aumentado de tamaño. Algunos linfonodos calcificados. No se observan lesiones óseas destructivas en el esqueleto torácico.

IMPRESIÓN DIAGNÓSTICA:
Atelectasias y bronquiectasias de aspecto secuelar principalmente los lóbulos superiores compatible con secuela de TBC. Los focos de ocupación del espacio aéreo superiores posiblemente se encuentran en el mismo contexto fibroso secuelar, sin embargo no es posible descartar de forma categórica actividad. Se sugiere controlar.